Hallazgos: Examen técnicamente adecuado, con buena opacificación de la arteria pulmonar y sus ramas. No se observan defectos de llene en el árbol arterial pulmonar compatibles con trombos. Tronco de la arteria pulmonar de 18 mm de diámetro. Cámaras cardiacas de tamaño conservado, con relación VD/VI < 1. Grandes vasos mediastínicos sin alteraciones. Ateromatosis calcificada aórtica y de tronco de la arteria carótida común izquierda. Adenopatías subcarinales de hasta 12 mm. Linfonodos calcificados mediastínicos de hasta 9 mm en su diámetro mayor No se observa derrame pleural ni pericárdico. Árbol traqueo-bronquial principal permeable. Opacidades reticulares irregulares de predominio hacia la periferia de lóbulos superiores, principalmente en segmento anterior del LSI y língula, con áreas de respeto subpleural, asociados a algunas bronquiectasias por tracción y a opacidades parcheadas en vidrio esmerilado. Leve engrosamiento bronquial bilateral con areas parchadas de opacidad en vidrio esmerilado. Esqueleto torácico sin lesiones destructivas.
Impresión: Examen sin evidencias de tromboembolismo pulmonar. Signos sugerentes de enfermedad pulmonar intersticial difusa con elementos de fibrosis, sin panalizacion, con patrón inconsistente con UIP. Engrosamiento bronquial bilateral, asociado a areas de opacidad en vidrio esmerilado en ambos pulmones, sugerente de proceso inflamatorio - Infeccioso . Adenopatías subcarinales. Ateromatosis calcificada aórtica y carótida común izquierda.